TC de tórax

Descripción de hallazgos:
Árbol traqueo bronquial principal permeable. Cánula de Traqueostomía bien posicionada. En el campo pulmonar derecho persiste una extensa opacidad parenquimatosa que ocupa gran parte de la región central del lóbulo superior, han disminuido las imágenes de relleno alveolar que comprometían al lóbulo inferior y a la periferia de la lesión recién descrita, al interior de esta lesión el realce es heterogéneo tras la inyección de medio de contraste, lo que puede reflejar áreas de necrosis. Ha disminuido el derrame pleural derecho, alcanza un espesor aproximado de 3,5 cm, no se ve signos de loculación. El campo pulmonar izquierdo no presenta áreas de condensación ni masas pulmonares, sin variaciones significativas de los signos de enfermedad pulmonar difusa ni fibrosis pulmonar. En cuanto a las adenopatías mediastínicas estas persisten de similar tamaño, persistiendo también las adenopatías cervicales bajas a derecha. Hay un proceso inflamatorio caracterizado por aumento de la densidad del tejido adiposo y presencia de burbujas en el plano de la fascia pectoral derecha, sin evidentes colecciones, que no estaba presente en el estudio previo.

Impresión:
Disminución de la opacidades de relleno alveolar en el lóbulo inferior derecho, posiblemente de origen infeccioso; persiste sin variación significativa una extensa imagen ocupando la región central del lóbulo superior derecho ¿neoplásica? Persisten adenopatías mediastínicas cervicales bajas e hiliares a derecha. Ha aumentado levemente el derrame pleural derecho. Extenso proceso inflamatorio de la pared torácica derecha con presencia de burbujas en el plano facial ¿fasceitis?